TOMOGRAFÍA COMPUTADA DE TÓRAX

DESCRIPCIÓN DE HALLAZGOS:
Tubo endotraqueal bien situado. Derrame pleural bilateral de leve a moderada cuantía. Condensación prácticamente global y disminución de volumen de los lóbulos inferiores. Ambos presentan zonas hipodensas subsegmentarias en su espesor. El lumen del bronquio del lóbulo inferior derecho está complemetamente ocupado por secreciones. También se observa acúmulo de secreciones en la pared posterior del bronquio fuente izquierdo, sin embargo se observa permeable el lumen. El tronco de la arteria pulmonar se observa de calibre en el límite normal superior. Catéter de la arteria pulmonar con su extremo distal en arteria interlobar derecha. No se identifica imágenes de trombo en el lecho arterial pumonar, hasta ramas segmentarias. No se observa derrame pericárdico. Cámaras cardiacas de tamaño normal. Ateromatosis cálcica aórtica. No se observan linfonodos mediastínicos aumentados de tamaño.